TOMOGRAFÍA COMPUTADA DE TÓRAX

DESCRIPCIÓN DE HALLAZGOS:
Árbol tráqueo bronquial principal permeable. No se observan imágenes de condensación. Se observan múltiples nódulos sólidos que se describen: - 5 mm en el segmento medial del LM (imagen 69). - 2 mm en el segmento lateral de LM (imagen 68). - 3 mm en segmento lateral LM (imagen 78). - 6 mm del segmento superior del LID (imagen 74). - 5 mm en el segmento basal posterior del LID, imagen (110). - 3 mm en el segmento anterior del LSI (imagen 57). - 3 mm en segmento basal posterior del LII (imagen 93) Superficies pleurales y pericardio sin alteraciones. Corazón de tamaño normal. Calcificaciones en plano valvular mitral. Grandes vasos mediastínicos de calibre y trayecto conservado. Placas ateromatosas calcificadas de pared aórtica. No se observan linfonodos mayores a 10 mm en el mediastino. Linfonodos supraclaviculares de hasta 8 mm. No se observa lesiones traumáticas ni destructivas en el esqueleto torácico.

IMPRESIÓN:
Nódulos pulmonares bilaterales de aspecto secundario. Ateromatosis aórtica.